TC de tórax
Hallazgos: Tráquea y bronquios principales permeables. En el parénquima pulmonar no se observan nódulos ni focos de condensación. No se observa derrame pleural. Vasos mediastínicos principales de configuración normal. Silueta cardíaca de tamaño normal. No se observan linfonodos aumentados de tamaño.
Impresión: Examen sin hallazgos de extensión intratorácica de su enfermedad de base.